TC de tórax
Hallazgos: Vía aérea principal permeable. No se observan imágenes de condensación ni nódulos mayores a 5 mm. Superficies pleural y pericárdica sin alteraciones. Corazón de tamaño normal. Grandes vasos mediastínicos de trayecto y calibre normal. No se observan linfonodos mediastinos aumentados de tamaño. Esqueleto torácico sin lesiones óseas destructivas ni infiltrativas. Linfonodos cervicales izquierdos de hasta 7 mm, sin cambios.
Impresión diagnóstica: Examen sin hallazgos significativos.